Informe de TC de tórax
Hallazgos: Vía aérea principal permeable, con abundantes secreciones a nivel de la tráquea. No se observan focos de condensación. Tenues opacidades en vidrio esmerilado periféricas bibasales, que puede estar dado por fenómenos hipoventilatorios. Imágenes nodulares periféricas en los lóbulos inferiores, la mayor de 6 mm en segmento superior del lóbulo inferior izquierdo. Leve derrame pleural izquierdo con componente cisural, con densidad mayor de 20 UH que sugiere algún grado de contenido hemático. Corazón aumentado de tamaño, con crecimiento del ventrículo izquierdo. Calcificaciones en arterias coronarias Aorta ascendente mide 42 mm; aorta y troncos supraaórticos elongados y con placas ateromatosas calcificadas parietales. Linfonodos mediastínicos de hasta 10 mm. Fracturas costales izquierdas desde la 6 a 11º costillas levemente desplazadas, con cabalgamiento del 8vo arco y doble rasgo de fractura del 10mo arco. Aumento de volumen y densidad de las partes blandas de la pared torácica lateral izquierda, con algunas burbujas de gas en su espesor. Imágenes nodulares hipodensas renales bilaterales, posiblemente quistes. Calcificaciones en las partes blandas adyacentes a la articulación glenohumeral derecha. Imágenes vertebrales hipodensas de aspecto no agresivo, posiblemente hemangiomas.
Impresión: Fracturas costales izquierdas algunas de ellas desplazadas, con doble rasgo en el 10º arco. Derrame pleural izquierdo leve. Pequeño hematoma de las partes blandas de la pared torácica izquierda. Nódulos pulmonares bibasales de naturaleza indeterminada, que pudieran ser de origen inflamatorio. Cardiomegalia. Dilatación de aorta ascendente y ateromatosis aortocoronaria.